Informe de TC de tórax
Descripción de hallazgos: Árbol tráqueo-bronquial principal permeable. Grandes vasos mediastínicos de trayecto y calibre normal. Aorta ascendente de 29 mm de diámetro. Aorta descendente de 20 mm de diámetro. Tronco arteria pulmonar de 28 de diámetro. Pulmones bien insuflados, sin imágenes de condensación ni nódulos. No se observa derrame pleural. No se observan linfonodos mediastínicos aumentados de tamaño. Corazón de tamaño normal.
Impresión diagnóstica: Examen sin evidencia de diseminación secundaria en el tórax.